Hallazgos: Árbol tráqueo-bronquial principal permeable. Grandes vasos mediastínicos de trayecto y calibre normales. Calcificaciones parietales aorticas Pulmones bien insuflados, sin imágenes de condensación. Enfisema centroacinar y paraseptal, distribuido preferentemente en lóbulos superiores y segmentos superiores de los lóbulos inferiores. . Numerosos nódulos pulmonares sólidos (al menos 9) menores a 5 mm, de naturaleza indeterminada distribuidos en todos los lóbulos pulmonares. No se observa derrame pleural. No se observa linfonodos mediastínicos aumentados de tamaño. Corazón de tamaño normal. Calcificaciones en arterias coronarias.
Impresión: Enfisema pulmonar. Nòdulos pulmonares bilaterales de naturaleza indeterminada. Ateromatosis calcica aortica y coronaria.